TC de tórax

Hallazgos:
Árbol traqueo-bronquial principal permeable. Pulmones sin imágenes de condensación ni nódulos sospechosos. Superficies pleurales y pericardio sin alteraciones. Corazón de tamaño normal. Grandes vasos mediastínicos de trayecto y calibre normales. No se observa linfonodos mediastínicos aumentados de tamaño. Esqueleto torácico sin lesiones. Cambios degenerativos multisegmentarios e incurvación escoliótica de columna dorsolumbar de convexidad izquierda. Hernia hiatal por deslizamiento, con fondo gástrico ascendido al tórax.

Impresión:
Examen sin evidencia de diseminación secundaria de primario conocido. Hernia hiatal.